Informe de TC de tórax
Hallazgos: Vía aérea principal permeable. No se observa focos de condensación. Persisten tres pequeños nódulos subpleurales de hasta 4 mm bilaterales (imágenes 44, 84 y 62) sin variaciones, de aspecto no agresivo. No han aparecido nuevos nódulos. No se observa derrame pleural. Grandes vasos mediastínicos permeables y de calibre conservado, con placas de ateroma parietales parcialmente calcificadas aórticas. La vena braquiocefálica izquierda es pequeña, lo que sugiere trombosis crónica. Corazón de tamaño normal. Calcificaciones coronarias. Linfonodos mediastínicos de tamaño normal. Pequeño nódulo hipodenso tiroideo derecho. Reservorio pectoral subcutáneo izquierdo con catéter con extremo distal en vena innominada. Esqueleto torácico sin lesiones infiltrativas. Incurvación escoliótica de columna dorsal inferior de convexidad izquierda.
Impresión diagnóstica: Sin cambios significativos.